TC de tórax

Descripción de hallazgos:
Vía aérea principal permeable. Focos de condensación bilaterales y algunas opacidades en vidrio esmerilado, de distribución periférica y peribroncovascular, comprometiendo todos los lóbulos pulmonares, predominantemente las regiones basales. Pequeño nódulo pulmonar calcificado basal izquierdo, benigno. No se observa derrame pleural ni neumotórax. Grandes vasos mediastínicos de calibre normal. Corazón discretamente aumentado de tamaño. No se observa derrame pericárdico. No se identifican adenopatías. No se aprecian lesiones óseas traumáticas ni de carácter agresivo. Clips quirúrgicos en el lecho vesicular. Bazo con pequeños granulomas calcificados.

Impresión:
Neumonía multifocal, con patrón altamente sugerente de COVID-19. Cardiomegalia leve.